TC de tórax

Antecedentes:
Obs enfermedad de Bechet. Panuveítis recurrente.

Hallazgos:
Aorta de trayecto y calibre conservado, sin engrosamientos parietales o, estenosis o dilatación. Troncos supraaórticos permeables y de calibre normal. Como variante la arteria vertebral izquierda nace del cayado aórtico. Arteria principal y circulación pulmonar de calibre conservado, permeable, sin dilatación o engrosamiento parietal. Corazón de tamaño normal. Tráquea y bronquios permeables. Parénquima sin focos de condensación o nódulos mayores de 5 mm. Superficies pleurales normales. No se observan lesiones óseas.

Impresión:
Examen sin hallazgos significativos.